Hallazgos:
Aorta torácica permeable. No se observa flap de disección ni hematoma intramural. Similar engrosamiento parietal circunferencial del arco aórtico y de los troncos supraaórticos hasta 4 mm, persiste estenosis severa proximal de AC común izquierda y oclusión proximal de la arteria subclavia izquierda. Origen de arterias coronarias permeables. Placas de ateroma calcificadas y no calcificadas de la aorta descendente, algunas hipodensas de superficie irregular. Tronco arterial pulmonar dilatado, mide 32 mm. Corazón globalmente aumentado de tamaño, con predominio de las cavidades izquierdas. No se observa derrame pericárdico. Derrame pleural bilateral leve, de menor cuantía que en examen previo. No se observaron adenopatías. Vía aérea principal permeable. Han disminuidos los signos de edema pulmonar. No se observa focos de condensación ni nódulos de carácter sospechoso. Banda parenquimatosa atelectásica basal izquierda. Catéter doble lumen derecho con extremo distal insinuado en aurícula derecha. Sin lesiones óseas de carácter agresivo.

Impresión diagnóstica:
Disminución del derrame pleural bilateral y de los signos de edema pulmonar. Resto sin cambios significativos.